Tomografía computada de tórax
Descripción de hallazgos: Reservorio de quimioterapia en región pectoral derecha con extremo distal en vena cava superior. Árbol traqueo-bronquial principal permeable, con opacidades en pared traqueal compatibles con secreciones mucosas. Leve engrosamiento de la pared bronquial. Sin imágenes de condensación. Opacidad triangular en relación a cisura izquierda (imagen 126) de 14 mm, no visible en examen previo. Superficies pleurales y pericardio sin alteraciones. Corazón de tamaño normal. Grandes vasos mediastínicos de trayecto y calibre normales. Arco aórtico con calcificaciones parietales. No se observan linfonodos mediastínicos aumentados de tamaño Esqueleto torácico con cambios degenerativos. Sin lesiones traumáticas ni infiltrativas evidentes.
Impresión: Lesión nodular nueva en relación a cisura izquierda, que podría ser de naturaleza inflamatoria, se sugiere controlar. Ateromatosis aórtica.